TOMOGRAFÍA COMPUTADA DE TÓRAX

DESCRIPCIÓN DE HALLAZGOS:
Árbol traqueo bronquial principal permeable. No se observan imágenes de condensación, signos de enfermedad intersticial ni nódulos. Superficies pleurales y pericardio sin alteraciones. Corazón de tamaño normal. Grandes vasos mediastínicos de calibre y trayecto conservados. No se observaron adenopatías. Esqueleto torácico sin lesiones traumáticas ni infiltrativas evidentes. Disminución difusa de la densidad hepática. Hernias diafragmáticas anteriores posteriores, con contenido adiposo.

IMPRESIÓN DIAGNÓSTICA:
Esteatosis hepática difusa.